TOMOGRAFÍA COMPUTADA DE TÓRAX
DESCRIPCIÓN DE HALLAZGOS: Tráquea permeable, bronquios principales parcialmente permeables. Engrosamiento bronquial bilateral con impactación mucosa en la vía aérea. Pequeño foco de condensacion con atelectasia en segmento basal medial del LII. Nodulo subsolido de 5mm en segmento posterior del LSD (Imagen 77). Se observan imágenes de árbol en brote, nódulos centrolobulillares y algunas opacidades focales en vidrio esmerilado, que se distribuyen de manera multifocal, mayor magnitud en el lóbulo superior derecho y lóbulo medio. Bandas atelectásicas finas en língula y lóbulo medio. Superficie pleural y pericárdica sin alteraciones. Grandes vasos mediastínicos de grosor y calibre normal. Ateromatosis aortica calcificadas. Corazón de tamaño normal. No se observa linfonodos mediastínicos aumentados de tamaño. Cambios degenerativos en columna dorsal. No se observan lesiones traumáticas ni infiltrativas.
IMPRESIÓN: Cambios inflamatorios bronquiales y signos de bronquiolitis infecciosa de predominio derecho.